Tomografía computada de tórax

Descripción de hallazgos:
Vía aérea principal permeable. No se observa imágenes de condensación. Nódulo pulmonar sólido de bordes definidos hipovascular, de 27 x 25 mm de diámetros máximos, en el segmento superior del lóbulo inferior izquierdo, que amputa un bronquio segmentario, no contacta la pleura. Nódulos pulmonares sólidos bilaterales de distribución aleatoria, uno de ellos cavitado en el lóbulo superior izquierdo, en el mayor de los otros de 11 mm en el segmento basal anterior del lóbulo inferior derecho. Disminución de volumen del lóbulo superior derecho con atelectasias y bronquiectasias quísticas y varicosas de aspecto secuelar. Enfisema centrolobulillar y paraseptal leve. Superficies pleurales y pericardio sin alteraciones. Grandes vasos mediastínicos de calibre conservado. Ateromatosis aórtica. Corazón de tamaño normal. Adenopatía subaórtica de 10 mm. No se observa lesiones óseas destructivas en el esqueleto torácico.

Impresión:
Nódulos pulmonares que impresionan corresponder a compromiso secundario. Adenopatía subaórtica. Atelectasia cicatricial parcial del LSD. Enfisema pulmonar. Ateromatosis aórtica.